Informe de TC de tórax
Descripción de hallazgos: Árbol traqueo-bronquial principal permeable. Engroamiento peribronquial bilateral. Focos de condensación en segmentos basales y parcial de los segmentos superiores de ambos lóbulos inferiores. Bandas atelectásicas en el lóbulo superior derecho. Moderado derrame pleural bilateral. Mínimo derrame pericárdico. Corazón de tamaño normal. Grandes vasos mediastínicos de calibre normal, con calcificaciones parietales aórticas. No se observan linfonodos mediastínicos ni hiliares aumentados de tamaño. Espondilosis dorsal.
Impresión: Moderado derrame pleural bilateral. Mínimo derrame pericárdico. Focos de condensación en lóbulos inferiores. Ateromatosis cálcica aórtica.